Hallazgos:
Árbol tráqueo-bronquial principal permeable. Se identifican una masa pulmonar con calcificaciones periféricas gruesas, en el segmento apical del lóbulo superior derecho. Además, se observan varios nódulos pulmonares sólidos bilaterales que miden hasta 7mm y 4 nódulos calcificados en el pulmón derecho. Engrosamientos pleurales en el aspecto latero posterior del hemitórax derecho, de hasta 7mm, uno de ellos calcificado. No se observa derrame pleural. Se identifican adenopatías prevasculares, paratraqueal superior derecho, paraaortico, paratraqueal inferior derecho, mamaria interna izquierda, subcarinal, hiliares derechas, subaortica y paraesofagicas izquierdas, algunas de ellas calcificadas. Grandes vasos mediastínicos de trayecto normal, la aorta ascendente y descendente con leve aumento de su calibre, miden 41 y 33mm respectivamente, con calcificaciones parietales El tronco de la arteria pulmonar mide 29mm. Corazón de aumentado de tamaño, con calcificaciones coronarias y valvulares. Nódulo tiroideo derecho de 24mm. Vía biliar intra y extrahepática dilatada, con imágenes sospechosas de calculo en su lumen. Adelgazamiento cortical renal bilateral.

Impresión:
Masa pulmonar del lóbulo superior derecho, posiblemente neoplásica. Nódulos pulmonares bilaterales sólidos de naturaleza indeterminada. Nódulo tiroideo derecho. Severa dilatación de la vía biliar intra y extrahepática. Probable coledocolitiasis.